Tomografía computada de tórax

Descripción de hallazgos:
Reemplazo de la aorta ascendente, con líquido en torno a ella, con un espesor de aproximadamente 2,7 cm con tenue realce de sus paredes. No se observa gas peri protésico. Moderado derrame pericárdico, con discreto realce parietal, electrodos percutáneos adyacentes a la pared libre del ventrículo derecho. Válvula protésica aórtica bien posicionada. Endoprotesis de aorta descendente sin evidencias de filtración, tronco supra aórtico permeables. Disección del tronco arterial braquiocefálico y tercio proximal de subclavia izquierda. Derrame pleural bilateral moderado sin realce de las hojas pleurales. Atelectasia pasiva de ambos lóbulos inferiores. Tráquea y vía aérea central permeable. Sonda enteral por esófago torácico con extremo distal dirigido al abdomen. Mínimo neumotórax derecho. Cerclaje de alambre esternal continuo. Leve cantidad de líquido en torno a la sutura de alambre esternal, no hay evidencias de osteolisis.

Impresión:
Control precoz de reemplazo de la aorta ascendente. Moderada cantidad de líquido en torno a la prótesis de aorta ascendente, sin evidencia de colección. Derrame pericárdico y pleural bilateral. Atelectasia pasiva de lóbulos inferiores.